TOMOGRAFÍA COMPUTADA DE TÓRAX

HALLAZGOS:
Arteria pulmonar y sus ramas lobares y segmentarias permeables, sin imágenes intraluminales sugerentes de trombos. Relacion ventrículo derecho-izquierdo es igual a 1. Tronco de la arteria pulmonar mide 30 mm de diámetro. Aorta de trayecto y calibre normales Cavidades cardíacas aumentadas de tamano. No se observa derrame pericárdico ni derrame pleural. No observo linfonodos mediastinicos aumentados de tamaño. Tráquea y bronquios principales permeables. No se observa nódulos ni focos de condensación. En cortes abdominales altos, se observa hígado de contornos lobulados, con evidencias de shunt porto-sistemico y esplenomegalia.

IMPRESIÓN:
Examen sin signos actuales de TEP. Cardiomegalia. Signos de dano hepatico cronico asociado a hipertensión portal.